Informe de TC de tórax
Hallazgos: Examen técnicamente adecuado, con buena opacificación de la arteria pulmonar y sus ramas. No se observan defectos de llene en el árbol arterial pulmonar compatibles con trombos. Tronco de la arteria pulmonar de 20 mm de diámetro. Cámaras cardiacas de tamaño conservado, con relación VD/VI < 1. Grandes vasos mediastínicos sin alteraciones. No se observan linfonodos mediastínicos aumentados de tamaño. Superficies pleurales y pericardio sin alteraciones. Vía aérea central permeable. Pulmones adecuadamente insuflados, sin imágenes de condensación ni nódulos mayores de 3 mm. Se observan tenues densidades nodulares centrolobulillares en vidrio esmerilado, difusas, de predominio en ambos lóbulos superiores. Disminución difusa de la densidad hepática. Algunos linfonodos aumentados de tamaño de hasta 6 mm en ligamento gastrohepatico y hepatoduodenal, hallazgo inespecífico, que puede traducir patología gastrointestinal o hepática.
Impresión: Examen sin evidencias de tromboembolismo pulmonar. Nódulos centrolobulillares que sugieren bronquiolitis, probablemente asociada a tabaquismo. Esteatosis hepática. Adenopatías del ligamento gastrohepatico y hepatoduodenal, según lo descrito, que se sugiere estudiar en forma dirigida.